Hallazgos:
Traquea y bronquios principales permeables. Engrosamiento difuso de las paredes bronquiales. Opacidades en árbol en brote, especialmente en ambos lóbulos superiores, asociado a áreas de menor densidad del parénquima pulmonar, hacia ambos lóbulos inferiores. No observo adenopatías o masas mediastínicas, corazón y grandes vasos de calibre y configuración normales. Escasas calcificaciones del arco aórtico.

Impresión:
Alteración de la vía aérea, de patrón obliterativo hacia lóbulos inferiores, y con predominio de bronquiolitis e hipersecreción hacia lóbulos superiores.